Hallazgos:
Pequeño nódulo de segmento anterior del lóbulo superior derecho que no presenta cambios de morfología ni tamaño. No han aparecido otros nódulos. No se observan focos de condensación ni signos de enfermedad intersticial. Grandes vasos de configuración y calibre conservado. Corazón de tamaño normal. No se observa linfonodos hiliares o mediastínicos aumentados de tamaño. Glándulas suprarrenales normales.

Impresión diagnóstica:
Nódulo pulmonar derecho, sin cambios al comparar con estudios anteriores.